Hallazgos: Examen técnicamente adecuado, con buena opacificación de la arteria pulmonar y sus ramas. Defecto de llene a nivel del origen de la rama arterial del segmento basal anterior del LID y pequeño trombo en rama para el segmento basal lateral del mismo lado, con recanalización periférica, compatibles con trombos crónicos. Tronco de la arteria pulmonar de 31 mm de diámetro. Cámaras cardiacas de tamaño conservado, con relación VD/VI < 1. Hipertrofia del VI. Ateromatosis cálcica aórtica. Nódulos tiroideos bilaterales. Superficies pleurales y pericardio sin alteraciones. Árbol traqueo-bronquial principal permeable. Pulmones adecuadamente insuflados, sin imágenes de condensación. Imagen nodular periférica de 21 mm en el segmento basal anterior del LID. Nódulo esclerótico de 7 mm, de contornos irregulares, en el cuerpo vertebral T2. Colelitiasis de 37 mm.
Impresión: Tromboembolismo pulmonar segmentario basal del LID, de aspecto crónico. Opacidad nodular periférica del segmento basal anterior del LID que puede corresponder a secuela parenquimatosa del TEP. Ateromatosis cálcica aórtica. Nódulos tiroideos bilaterales. Colelitiasis.